Descripción de hallazgos: Se compara con TAC previo del 5 de enero de 2010. Los pequeños nódulos pulmonares bilaterales no mayores de 3 a 4 mm. de diámetro no presentan variaciones. No han aparecido nuevos nódulos pulmonares. El árbol tráqueo bronquial principal se observa permeable. No se observa linfonodos mediastínicos aumentados de tamaño. Cámaras cardiacas de tamaño normal. No se observa derrame pleural. No se observa derrame pericárdico.